Informe de TC de tórax
Hallazgos: Árbol traqueo bronquial principal permeable. Estructuras vasculares mediastínicas sin alteraciones. No se observa linfonodos mediastínicos aumentados de tamaño. Nódulo de 2 mm de diámetro en el segmento ápico posterior del lóbulo superior izquierdo. Nódulo de 2 mm de diámetro en el segmento apical del lóbulo superior derecho. Nódulo de 2 mm en el segmento posterior del lóbulo superior derecho. Finas bandas atelectásicas en los lóbulos inferiores. Cámaras cardíacas de tamaño normal. Calcificaciones en arteria coronaria izquierda. Calcificaciones en las paredes aórticas. Lesión lítica de 3 cm de diámetro en el manubrio esternal. Lesión lítica de la primera vértebra dorsal, con compromiso de láminas y apófisis transversas. Lesión lítica en el cuerpo vertebral de T3.
Impresión: Pequeños nódulos pulmonares de naturaleza indeterminada.